Informe de TC de tórax
Descripción de hallazgos: Árbol tráqueo-bronquial principal permeable. Se observan múltiples y extensas condensaciones cavitadas, de paredes gruesas irregulares en ambos lóbulos superiores marginadas por opacidades en vidrio esmerilado y otros más pequeños en segmentos superior del lóbulo inferior derecho y medial del lóbulo medio, de distribución peribroncovascular y periférica. Asociado se observan pequeños focos de relleno alveolar confluentes y nódulos controlobulilalres en árbol en brote en LSD, segmento medial del LID y segmento lingular del LSI. No se observa derrame pleural ni neumotórax. Adenopatías paratraqueales derechas inferiores, sub carinales e hiliares derechas, de hasta 16mm. Corazón de tamaño normal. Pericardio sin alteraciones. Grandes vasos mediastínicos de trayecto y calibre normal. No se observa lesiones óseas destructivas. Incidentalmente se observa una lesión con densidad de grasa, ovalada, bien definida de 10mm en la glándula supra renal izquierda, sugerente de mielolipoma.
Impresión diagnóstica: Múltiples focos de condensación cavitados bilaterales de predominio en lóbulos superiores asociado a signos de bronquiolitis.Considerar como primera opción etiología por micobacteria. Adenopatías mediastínicas. Imagen sugerente de mielolipoma supra renal izquierdo.